Tomografía computada de tórax

Hallazgos:
Aorta torácica permeable y de calibre normal, no se observa flap de disección, hematoma intramural ni placas ateromatosas. Disminución de calibre y elongación de la aorta en la zona de transición arco - istmo, concordante con el antecedente clínico. No se observa dilatación de arterias mamarias ni de arterias intercostales. Las medidas de la aorta son las siguientes (en mm). - Plano valvular: 16 x 18 - Región sinusal: 22 x 23 x 24 - Unión sino tubular: 19 x 21 - Aorta ascendente proximal: 20 x 22 - Aorta ascendente distal: 22 x 22 - Arco transverso: 18 x 19 - Istmo: 11 x 10 (mínimo diámetro aórtico, aprox 35% del diámetro de la aorta descendente). - Aorta descendente proximal: 14 x 15 - Aorta descendente distal: 13 x 12 Troncos supraaórticos y arterias coronarias permeables en los orígenes. Como variante anatómica, la arteria vertebral izquierda nace del arco aórtico. Corazón de tamaño normal, válvula aórtica tricúspide. Paredes ventriculares de grosor normal. No se observa derrame pericárdico. Fracción de eyección del VI estimada en 60%. Tronco arterial pulmonar de calibre normal, permeable, así como sus ramas. No se observa derrame pleural. Vía aérea principal permeable. No se observan focos de condensación ni nódulos. No se observan adenopatías ni lesiones óseas de carácter agresivo.

Impresión:
Control de coartación aórtica operada, sin signos de recoartación en este estudio morfológico.